Informe de TC de tórax
Hallazgos: Aorta torácica permeable, de calibre y trayecto conservados en todos sus segmentos. No se observan flap de disección ni hematoma parietal. Troncos supraaórticos permeables y de calibre normal. Leve calcificación parietal de la aorta torácica y de vasos supraaórticos. Tronco de la arteria pulmonar de calibre normal, mide 29 mm de diámetro. No se identifican trombos en sus ramas principales. Corazón de tamaño normal, no se observa derrame pericárdico. Calcificación parietal coronaria. Linfonodos mediastínicos e hiliares de tamaño normal. No se identifica derrame pleural ni neumotórax. Árbol traqueo-bronquial principal permeable. Leve engrosamiento parietal bronquial difuso, inespecífico. Pulmones hipoinsuflados, sin imágenes de condensación ni nódulos sospechosos. Esqueleto torácico sin lesiones traumáticas ni infiltrativas evidentes.
Impresión diagnóstica: Ateromatosis aortocoronaria y de vasos supraaórticos.